INFORME DE TC DE TÓRAX
HALLAZGOS: Árbol traqueobronquial principal permeable. Alteración de la arquitectura pulmonar caracterizada por tractos fibrosos pleuroparenquimatosos de predominio apical asociado a bronquiectasias por tracción y disminución de volumen de lóbulos superiores, no hay panal. Algunas imágenes de impactación mucosa bronquial. No observo nódulos pulmonares sospechosos. Foco mal delimitado de aumento de densidad vidrio esmerilado en el lóbulo inferior izquierdo de aspecto inflamatorio. No hay derrame pleural, ni pericárdico. No se demostró lesiones óseas destructivas. Corazón, y grandes vasos mediastínicos de calibre y trayecto normal, no hay adenopatías mediastínicas.
IMPRESIÓN DIAGNÓSTICA: Sin evidencia de diseminación torácica. Signos de fibroelastosis pleuropulmonar. Foco de aspecto inflamatorio en lóbulo inferior izquierdo.